Tomografía computada de tórax
Descripción de hallazgos: Árbol tráqueo-bronquial principal permeable. Con obstrucción de ambos bronquios de segmentos basales de lóbulos inferiores. Tubo endotraqueal bien situado. Leve a moderado derrame pleural. Algunas áreas de condensación subpleurales en ambos lóbulos inferiores. Grandes vasos mediastínicos de trayecto y calibre normal. Tronco de arteria pulmonar mide 27 mm. Ateromatosis calcica de la aorta. Corazón de tamaño normal. No se observa linfonodos mediastínicos aumentados de tamaño. Catéter yugular derecho, su extremo inferior en aurícula derecha. Enfisema subcutáneo de pared abdominal.
Impresión: Derrame pleural bilateral asociado a condensación atelectásica en ambos lóbulos inferiores.